TC DE TÓRAX
HALLAZGOS: Vía aérea central permeable. No se observa focos de condensación. Pequeño nódulo sólido de 3 mm en el segmento basal posterior del lóbulo inferior derecho (imagen 187), sin cambios desde 2016. No han aparecido otros nódulos. No se observa derrame pleural. Corazón de tamaño normal. No se observa derrame pericárdico. Grandes vasos mediastínicos de trayecto y calibre normales. No se observa adenopatías mediastínicas, hiliares ni axilares. Tiroides aumentada de tamaño con nódulos bilaterales de hasta 14 mm, sin cambios. Reservorio de quimioterapia espesor del tejido celular subcutáneo de la región pectoral derecha con extremo distal en AD. No se observa lesiones óseas destructivas.
IMPRESIÓN: Sin evidencia de diseminación torácica del primario conocido. Bocio nodular.